Tomografía computada de tórax

Hallazgos:
En el presente control no se observa opacidades en vidrio esmerilado. Atelectasias subsegmentarias en ambos lóbulos inferiores. No se observa derrame pleural ni pericárdico. Vasos mediastínicos de calibre normal con placas de ateroma aórticas, algunas calcificadas. Cámaras cardíacas de tamaño normal. Catéter venoso central derecho con extremo inferior en aurícula derecha. No se observan linfonodos mediastínicos aumentados de tamaño. Esqueleto óseo sin alteraciones relevantes. Tiroides aumentado de tamaño, con calcificaciones.

Impresión:
Atelectasias bibasales. Ateromatosis aórtica. Bocio.